TC de tórax

Hallazgos:
Árbol traqueo-bronquial principal permeable. Pequeños nódulos periféricos bilaterales con aspecto de impactaciones mucosas en la vía aérea distal del lóbulo medio y lóbulos superior e inferior derecho. No se identifica imágenes de condensación ni nódulos mayores de 5 mm. Tenues micronódulos periféricos en los lóbulos superiores, mal definidos, posiblemente bronquiolitis respiratoria en relación con hábito tabáquico. Leve enfisema centroacinar y paraseptal, de predominio a derecha. Superficies pleurales y pericardio sin alteraciones. Corazón de tamaño normal. Grandes vasos mediastínicos de trayecto y calibre normales. No se observa linfonodos mediastínicos aumentados de tamaño. Esqueleto torácico sin lesiones traumáticas ni infiltrativas evidentes. Reservorio de quimioterapia en región pectoral derecha, con extremo distal de catéter en vena cava superior.

Impresión:
Examen sin signos de diseminación intratorácica de primario conocido. Leve enfisema pulmonar.